Informe de TC de tórax

Descripción de hallazgos:
Examen limitado por artefacto de movimiento respiratorio, lo que degrada la calidad de la imagen. Adecuada opacificación de la arteria pulmonar y sus ramas. No se observan defectos de llene en el árbol arterial pulmonar compatibles con trombos. El tronco de la arteria pulmonar mide 30 mm. Aumento de tamaño de la aurícula izquierda. La relación VD/VI es menor a 1. Leve derrame pericárdico. Grandes vasos mediastínicos sin alteraciones. Linfonodos mediastínicos levemente aumentados de tamaño. Derrame pleural laminar bilateral. Árbol traqueobronquial principal permeable. Focos de relleno alveolar multifiocales mal definidos, confluentes en el segmento apico-posterior del LII, asociado a vidrio esmerilado de distribución parcheada, asociados a un patrón reticular y algunos nódulos centrolobulillares. Engrosamiento septal mayor hacia las bases. Esqueleto toráxico sin evidencia de lesiones traumáticas o destructivas.

Impresión diagnóstica:
Examen negativo para tromboembolismo pulmonar. Focos de relleno alveolar multifocal, que pueden estar en el contexto de un proceso inflamatorio-infeccioso. Derrame pleural laminar bilateral. Cardiomegalia. Aumento de calibre del tronco de la arteria pulmonar.